INFORME DE TC DE TÓRAX
ANTECEDENTES CLÍNICOS: Limitación al flujo aéreo, control de nódulo pulmonar. Se cuenta con exámenes previos de 2014 y 1015.
HALLAZGOS: Vía aérea principal permeable. No se observa focos de condensación. Nódulo sólido bien delimitado peribroncovascular en el segmento anterior del lóbulo superior derecho de 9 mm, que no ha variado en tamaño respecto a examen previo. No se observan otros nódulos media de 5 mm. No se observa derrame pleural. Grandes vasos mediastínicos de calibre normal, con algunas placas de ateroma parcialmente calcificadas en la aorta. Corazón con discreto aumento de tamaño de la aurícula izquierda. No se observa derrame pericárdico. Linfonodos mediastínicos de tamaño normal. Pequeña hernia hiatal por deslizamiento. Esqueleto torácico sin lesiones infiltrativas. Calcificaciones en partes blandas perihumerales derechas.
IMPRESIÓN: Nódulo pulmonar del lóbulo superior derecho de naturaleza indeterminada, estable en tamaño desde 2014. Ateromatosis aórtica